Informe de TC de tórax
Descripción de hallazgos: Vía aérea central permeable. Focos peribronquiales de opacidad en vidrio esmerilado en segmento apical del lóbulo superior derecho. Pequeñas opacidades nodulares centrolobulillares en ápice pulmonar izquierdo. No se identifican nódulos pulmonares de aspecto sospechoso. Moderado derrame pleural izquierdo y leve derecho, sin signos de loculación. Asocia atelectasia parcial ambos lóbulos inferiores. Corazón de tamaño conservado. Pericardio sin alteraciones. Placas parietales calcificadas aórticas y coronarias. En este estudio sin contraste no identifico adenopatías hiliares o mediastínicas. Esqueleto torácico sin lesiones agresivas. Cambios respecto de aspecto edematoso de la pared torácica. En segmentos visibles del abdomen se aprecian múltiples lesiones hipodensas hepáticas irregulares, que si bien no son caracterizables en este estudio, pueden corresponder a metástasis de primario conocido. Filtro de vena cava. Ascitis
Impresión diagnóstica: Focos de vidrio esmerilado y opacidades centrolobulillares apicales de aspecto inflamatorio infeccioso. Derrame pleural bilateral, siendo moderado izquierdo y leve a derecha, con atelectasia parcial de lóbulos inferiores. Ateromatosis aortocoronaria.